INFORME DE TC DE TÓRAX

HALLAZGOS:
Tubo endotraqueal a aprox. 5.5 cm de la carina Árbol tráqueo-bronquial principal permeable. Grandes vasos mediastínicos de trayecto y calibre normal. Pulmones moderadamente insuflados, sin imágenes de condensación ni nódulos. Enfisema paraseptal. Neumotorax derecho con tubo endopleural que ingresa por el 4° espacio intercostal y se apoya en pleura visceral. Burbuja de gas en mediastino anterior. Extenso enfisema subcutaneo y de partes blandas. Derrame pleural izquierdo de leve cuantía asociado a fenómenos atelectasicos basales. No se observa linfonodos mediastínicos aumentados de tamaño. Corazón aumentado de tamaño. Prótesis mitral Sonda nasoenteral avanzada a abdomen.

IMPRESIÓN:
Neumotorax derecho. Escaso neumomediastino y extenso. Enfisema subcutáneo. Derrame pleural izquierdo. Cardiomegalia